Tomografía computada de tórax

Antecedentes clínicos debe Ca testicular en control. Se dispone de tomografía computada previa del 15 de Noviembre del 2016 para comparar. Hallazgos. Tráquea y bronquios principales bifurcación de calibre normal, permeables. No se han agregado lesiones nodulares pulmonares ni áreas de condensación. Bandas atelectásicas subsegmentarias en lóbulo inferior derecho. No hay evidencias de derrame pleural. Corazón de tamaño normal. Arteria pulmonar de calibre conservado. Aorta calibre y trayecto normales. Tronco vasculares supraaórticos permeables. No se han agregado adenopatías en mediastino. Hiperplasia tímica de rebote. No se han agregado lesiones óseas. Leve hiperplasia glándula mamaria bilateral, sin cambios.

Impresión:
Control Ca testicular. Examen sin evidencias de diseminación al tórax.